INFORME DE TC DE TÓRAX

HALLAZGOS:
Los nódulos del lóbulo medio (imagen 179 y 181) no presentan cambios (7 mm aproximadamente). Enfisema centrolobulillar de distribución predominante en lóbulos superiores, sin cambios. No han aparecido otros nódulos pulmonares. Estructuras vasculares mediastínicas de trayecto y calibre normal. Placa calcificada en la pared del arco aórtico Corazón de tamaño normal. Pericardio fino. Pequeña calcificación en arteria coronaria DA.

IMPRESIÓN DIAGNÓSTICA:
Nódulos pulmonares con criterios de benignidad (estables en mas de dos años de control). Ateromatosis aórtica y coronaria leve.